Tomografía computada de tórax
Antecedentes clínicos: Neoplasia de colon. Dolor torácico estudio.
Hallazgos: Tráquea y bronquios permeables. No se observan focos de condensación o nódulos mayores de 3 mm. No se observa derrame pleural. Aorta torácica y arteria pulmonar de calibre conservado. Corazón de tamaño normal. El catéter de quimioterapia con su extremo en la región cervical inferior derecha, se relaciona con el trayecto de la vena vertebral derecha, sin embargo su posición intra o extraluminal no puede ser determinada con exactitud. No se observan adenopatías hiliares o mediastínicas. Linfonodos cervicales inferiores y axilares normales. Estructura ósea sin lesiones destructivas o infiltrativas. Leve acuñamiento de L1.
Impresión diagnóstica: Catéter de quimioterapia mal posicionado, con extremo en la región cervical inferior derecha